TC de tórax

Hallazgos:
Examen técnicamente adecuado, con buena opacificación de la arteria pulmonar y sus ramas. No se observan defectos de llene categóricos en el árbol arterial pulmonar compatibles con trombos. Dilatación del tronco de la arteria pulmonar, mide 42 mm a nivel de la bifurcación. Aorta torácica de calibre y trayecto conservado. Corazón de tamaño conservado en forma global, con leve aumento de tamaño del VD y relación VD/VI mayor a 1. Linfonodo subcarinal de 11 mm. Superficies pleurales y pericardio sin alteraciones. Árbol traqueo-bronquial principal permeable. Tubo traqueal a 42 mm de la carina. No se observan imágenes de condensación ni nódulos sospechosos. Atelectasias en regiones posteriores del pulmón derecho y del lóbulo inferior izquierdo, y de menor cuantía en lóbulo superior izquierdo. Esqueleto torácico sin lesiones de aspecto agresivo. Fractura antigua consolidada del 4º arco anterior costal izquierdo. Sonda enteral avanzada al estómago.

Impresión diagnóstica:
Examen sin evidencias de tromboembolismo pulmonar. Signos de hipertensión pulmonar. Atelectasias pulmonares bilaterales.